TC de tórax

Descripción de hallazgos:
Árbol traqueo-bronquial principal permeable. No se observa imágenes de condensaciones. Nódulo pulmonar sólido de 7 mm en el segmento basal anteromedial del lóbulo inferior izquierdo (imagen 247, serie 1). Nódulo sólido subpleural derecho de 3 mm en el segmento basal posterior del lóbulo inferior derecho (imagen 200, serie 1). Superficie pericárdica sin alteraciones. Corazón de tamaño normal. Grandes vasos mediastínicos de calibre y trayecto normales. Como variante anatómica, la arteria carótida común izquierda nace del tronco arterial braquio-cefálico derecho. No se observa linfonodos mediastínicos aumentados de tamaño. Esqueleto torácico sin lesiones destructivas.

Impresión:
Pequeños nódulos pulmonares bilaterales, de naturaleza indeterminada.